TC de tórax

Hallazgos:
Evaluación limitada parcialmente por artefactos de movimiento. Tráquea y bronquios principales permeables. No se observan focos de condensación pulmonares. Nódulo sólido periférico de 8 mm del segmento basal posterior del lóbulo inferior derecho (imagen 203). Nódulo en vidrio esmerilado de 5 mm del segmento basal lateral del lóbulo inferior derecho. Pequeño quiste subpleural del segmento basal posterior del lóbulo inferior izquierdo. Superficies pleurales sin alteraciones. Corazón aumentado de tamaño a expensas de las aurículas. Calcificaciones coronarias. Pericardio fino. Grandes vasos mediastínicos de trayecto y calibre normal. Ateromatosis aórtica y de vasos supraaórticos. No se observan linfonodos aumentados de tamaño. Hemangiomas de los cuerpos vertebrales T4 y T8. Bocio difuso y nódulos tiroideos.

Impresión:
Cardiomegalia. Pequeño nódulo pulmonar inferior derecho inespecífico. Ateromatosis aortocoronaria.